TC DE TÓRAX

HALLAZGOS:
Se obtuvo adecuada representación de la aorta torácica, con la inyección de contraste endovenoso. La aorta torácica es de calibre normal en sus distintos segmentos, origen habitual de las arterias coronarias. No hay evidencias de engrosamientos parietales ni realce que sugieran proceso inflamatorio aórtico. La arteria pulmonar es de calibre normal, sin defectos que sugieran tromboembolismo. Corazón de tamaño normal. No hay derrame pleural ni pericárdico. No se demostró adenopatías mediastínicas axilares ni supraclaviculares. No hay derrame pleural ni pericárdico. Pulmones adecuadamente insuflados, sin imágenes de condensación, nódulos o masas.

IMPRESIÓN DIAGNÓSTICA:
Sin hallazgos de significado patológico.